Informe de TC de tórax

Hallazgos:
Examen técnicamente adecuado, con buena opacificación de la arteria pulmonar y sus ramas. No se observan defectos de llene en el árbol arterial pulmonar compatibles con trombos. Tronco de la arteria pulmonar de 22 mm de diámetro. Cámaras cardiacas de tamaño conservado, con relación VD/VI < 1. Grandes vasos mediastínicos sin alteraciones. No se observan linfonodos mediastínicos aumentados de tamaño. No se observa derrame pleural ni pericárdico. Árbol traqueo-bronquial principal permeable. Pulmones hipoinsuflados, con algunas bandas atelectásicas izquierdas, sin imágenes de condensación ni nódulos. Esqueleto torácico con cambios degenerativos multisegmentarios. Calcificación mamaria derecha de 7 mm.

Impresión:
Examen negativo para TEP.